Tomografía computada de tórax

Hallazgos:
Examen limitado parcialmente por artefactos de movimiento. Pulmones hipoinsuflados. Árbol traqueo bronquial principal permeable. Pequeña opacidad mal definida subpleural en segmento anterior del LSD, inespecífica. Atelectasias subsegmentarias en ambas bases y bandas atelectásicas en língula. Enfisema centrolobulillar leve No se observan nódulos pulmonares. Superficies pleurales y pericardio sin alteraciones. Derrame pleural moderado bilateral, sin signos de loculación. Corazón de tamaño normal. Ateromatosis coronaria y calcificaciones en el plano valvular aórtico. Grandes vasos mediastínicos de calibres y trayectos conservados. Ateromatosis cálcica aórtica y troncos supra aórticos. No se observan linfonodos hiliares ni mediastínicos aumentados de tamaño Espondilosis multisegmentaria. Sin lesiones óseas destructivas.

Impresión diagnóstica:
Estudio sin evidencia de extensión torácica. Derrame pleural bilateral leve a moderado. Valvulopatía aórtica. Ateromatosis aórtica y coronaria.